Informe de TC de tórax
Descripción de hallazgos: Árbol tráqueo-bronquial principal permeable Enfisema difuso paraseptal y centroacinar, de predominio en lobulos superiores. Pequeñas calcificaciones nodulares en el segmento apical del lobulo superior derecho. Opacidad focal en vidrio esmerilado en el segmento apicoposterior del lobulo superior izquierdo, de aproximadamente 12 mm. Linfonodo paratraqueal inferior derecho discretamente aumentado de tamaño (12 mm) Grandes vasos mediastínicos de trayecto y calibre normal. Calcificaciones parietales de aorta, tronco arterial braquiocefálico y arteria subclavia izquierda Calcificación de linfonodo hiliar derecho Corazón de tamaño normal.